TC de tórax
Hallazgos: Tráquea y bronquios principales permeables. Vasos del mediastino de calibre y trayecto conservados. Tronco de la arteria pulmonar mide 25 mm. Calcificaciones parietales en aorta y coronarias. No se observa focos de condensación y nódulos pulmonares sospechosos. Atelectasia parcial del segmento posterior del lóbulo superior derecho. Leve derrame pleural izquierdo y laminar derecho. No se observa adenopatías mediastínicas. Corazón de tamaño conservado, no se observa derrame pericárdico. Marcado acuñamiento de cuerpos vertebrales dorsales medios. Hernia diafragmática con ascenso de parte del fondo gástrico y contenido adiposo al tórax, con leve cantidad de líquido adyacente. En el espesor de la hernia, a nivel paravertebral derecho se observa una adenopatía de 13 mm. Catéter central izquierdo con extremo distal en aurícula derecha. Tiroides aumentada de tamaño.
Impresión: Gran hernia diafragmática según lo descrito, con adenopatía abdominal ascendida al tórax. Leve derrame pleural bilateral. Ateromatosis aórtica. Acuñamientos vertebrales. Bocio.